TC de tórax

Hallazgos:
Árbol tráqueo-bronquial principal permeable. Pulmones sin imágenes de condensación. Pequeños nódulos pulmonares en el segmento apicoposterior de 2 mm (imagen 68) y en segmento anterior del lóbulo superior izquierdo (imagen 127), sin cambios significativos. No han aparecido nuevos nódulos sospechosos. Grandes vasos mediastínicos de trayecto y calibre normal. No se observa derrame pleural ni pericárdico. No se identifican adenopatías mediastínicas ni axilares. Corazón de tamaño normal. Esqueleto óseo torácico sin evidencia de lesiones infiltrativas evidentes. Reservorio de quimioterapia en región torácica superior izquierdo con catéter con su extremo distal en vena cava superior.

Impresión diagnóstica:
Pequeños nódulos pulmonares izquierdos, sin cambios respecto al examen previo.